Hallazgos: Árbol tráqueo-bronquial principal permeable. No se observan imágenes de condensación ni nódulos sospechosos. Atelectasias subsegmentarias en los segmentos superior del lóbulo inferior derecho y basal posterior del lóbulo inferior izquierdo. Superficies pleurales y pericardio sin alteraciones. No se observa derrame pleural. Corazón de tamaño normal. Cambios postquirúrgicos de cirugía de revascularización miocárdica, y reparación de la pared anterior apical del VI, asociada a un trombo aplanado adosado. Calcificación del plano valvular aórtico y de arterias coronarias. Dilatación del tronco de la arteria pulmonar, mide 31 mm a nivel de la bifurcación. El resto de los grandes vasos mediastínicos presentan trayecto y calibre normales. Ateromatosis cálcica aórtica y de los vasos supraaórticos. Como variante anatómica, presenta un origen común de las arterias innominadas y carótida izquierdas. No se observa linfonodos mediastínicos aumentados de tamaño. Esqueleto torácico sin lesiones de carácter agresivo. Cambios degenerativos de la columna dorsal. Alambres de esternotomía alineados y continuos. Caja de DAI en la región pectoral izquierda, con coils en vena cava superior y ventrículo derecho.
Impresión: Trombo intracavitario adosado a zona de reparación en el ventrículo izquierdo. Ateromatosis aortocoronaria y de los vasos supraaórticos. Signos de hipertension pulmonar. Cambios degenerativos de la columna dorsal.